TC DE TÓRAX

HALLAZGOS:
Vía aérea principal permeable. No se observan focos de condensación ni nódulos pulmonares mayores de 4 mm. No se observa derrame pleural. Persisten defectos de llene centrales y dilatación de ramas arteriales pulmonares lobar inferior derecha con extensión a ramas distales y en ramas segmentarias lateral del lóbulo medio, apical del lóbulo superior derecho y basales del lóbulo inferior izquierdo compatibles con trombos, de mayor tamaño y extensión que en Angiotac del 8 de Abril del 2015. Restantes vasos mediastínicos permeables y de calibre conservado. Corazón con una relación VD-VI mayor a uno. Linfonodos mediastínicos menores de 10 mm. Persiste nódulo tiroideo hipodenso izquierdo sin cambios. Esqueleto torácico sin lesiones destructivas.

IMPRESIÓN DIAGNÓSTICA:
Examen sin evidencias de diseminación de enfermedad de base. Tromboembolismo pulmonar lobar derecho y segmentario bilateral, con signos de sobrecarga ventricular derecha, según lo descrito. Nódulo tiroideo izquierdo. /addendum 30-Apr-15 Addendum creado por [NOMBRE] Addendum: INFORME SEGÚN PROTOCOLO RECIST V 1.1 LESIONES TARGET: No hay LESIONES NO TARGET: No hay.